INFORME DE TC DE TÓRAX

HALLAZGOS:
Vía aérea principal permeable. Leve dilatación bronquial en el lóbulo inferior izquierdo. Pulmones sin imágenes de condensación. Algunos nódulos (al menos 4) de hasta 6 mm en vidrio esmerilado en el lóbulo superior izquierdo. Superficie pleural y pericardio sin alteraciones. Grandes vasos mediastínicos de tamaño conservado. Corazón de tamaño normal. No se observan linfonodos mediastínicos aumentados de tamaño. Tiroides aumentada de tamaño en forma difusa, pequeño nódulo tiroideo derecho. No se observa lesiones óseas destructivas en el esqueleto torácico.

IMPRESIÓN:
Nódulos pulmonares en vidrio esmerilado en el lóbulo superior izquierdo, indeterminados. Se sugiere controlar en tres a seis meses. Bocio leve y nódulo tiroideo derecho.